Descripción de hallazgos:
Árbol tráqueo-bronquial principal permeable. Grandes vasos mediastínicos de trayecto y calibre normal. No se identifican masas mediastínicas. Pulmones bien insuflados, sin imágenes de condensación ni nódulos. No se observa derrame pleural. No se observa linfonodos mediastínicos aumentados de tamaño. Corazón de tamaño normal. Lesión focal hepática de 18 mm en el lóbulo izquierdo que puede corresponder a un hemangioma.

Impresión:
Lesión focal hepática como hallazgo incidental.